Hallazgos:
Árbol traqueo-bronquial principal permeable. Escasas secreciones adosadas a la pared de la tráquea. Parénquima pulmonar bien insuflado, de arquitectura normal, presenta extensas opacidades multifocales en vidrio esmerilado, con discreto respeto subpleural, que comprometen todos los lóbulos pulmonares, con predominio en el pulmón derecho. No se observan opacidades pulmonares nodulares ni cavitarias. Superficies pleurales sin alteraciones. No se aprecia derrame pleural. Corazón de tamaño aumentado. Moderado derrame pericárdico, mayor que en examen previo. Tronco de la arteria pulmonar mide 34 mm de diámetro. Ateromatosis cálcica en el arco aórtico, en la subclavia izquierda y en ramas coronarias izquierdas. No se observa linfonodos mediastínicos aumentados de tamaño. Compromiso infiltrativo difuso de la estructura ósea con lesiones líticas en cuerpos vertebrales dorsales, sin cambios significativos con estudios previos desde el 2015. En las imágenes disponible de abdomen superior se observa esplenomegalia gigante.

Impresión:
Patrón de vidrio esmerilado multifocal extenso cuyo diagnóstico diferencial incluye infección por germen oportunista, en especial Pneumocystis jirovecciy hemorragia pulmonar alveolar. Moderado derrame pericárdico, mayor que en estudio previo. Dilatación del tronco de la arteria pulmonar.